Tomografía computada de tórax
Descripción de hallazgos: Árbol tráqueo-bronquial principal permeable. Grandes vasos mediastínicos de trayecto y calibre normal. Corazón de tamaño normal. Enfermedad intersticial difusa, caracterizada por un patrón reticular asociado a bronquiectasias por tracción, de distribución preferente periférica y basal, no se aprecia panalización. Escasas áreas lobulares de atrapamiento aéreo. Pequeño nódulos calcificados de 3 mm en segmento lateral del lóbulo medio y de 2,5 mm en segmento superior del lóbulo inferior derecho. No hay imágenes de condensación. Leve ascenso del hemidiafragma derecho. No se observa derrame pleural. Pequeños linfonodos infracarinales calcificados, sin identificarse linfonodos mediastínicos mayores de 1 cm.
Impresión: Enfermedad intersticial difusa fibrosa, el patrón es no consistente con UIP. Considerar alveolitis alérgica extrinseca entre las posibles etiologías.